TC DE TÓRAX

HALLAZGOS:
Tráquea y bronquios principales permeables. Numerosos nódulos pulmonares bilaterales distribuidos al azar, en similar número que en estudio previo y que en general ha permanecido estables, salvo algunos de ellos que han aumentado de tamaño, como un nódulo del lóbulo superior derecho que mide 6 mm v/s 2 mm. en estudio previo (imagen 34), en lóbulo superior izquierdo que mide 4 mm. v/s 3 mm. en estudio previo (imagen 30). Algunos nódulos han disminuido de tamaño, por ejemplo un nódulo paracisural en el lóbulo medio, que mide 4 mm. v/s 6 mm. en estudio previo (imagen 103). Corazón y vasos del mediastino de calibre y trayecto normal, no se demostró adenopatías mediastínicas. Reservorio subcutáneo en tórax superior izquierdo con extremo distal en catéter en vena cava superior. No observo derrame pleural ni pericárdico. No observo lesiones óseas de tipo destructivas.

IMPRESIÓN DIAGNÓSTICA:
Múltiples nódulos pulmonares compatibles con implantes, que han tenido un comportamiento diverso al comparar con estudio previo, la mayoría permanece estable.